Tomografía computada de tórax

Hallazgos:
Vía aérea principal permeable. Opacidad en vidrio esmerilado peribroncovascular en segmento anterior del LSD. No se observa imágenes de condensación. Nódulo sólido de 4 mm (imagen 86) en segmento anterior del LSI. Nódulo sólido de 3 mm (imagen 173) en língula. Pequeños nódulos pulmonares calcificados bilaterales, benignos. Superficies pleurales y pericardio sin alteraciones. Corazón de tamaño normal. Placas cálcicas en vasos coronarios. Grandes vasos mediastínicos de trayecto y calibre normal. Placas de ateroma parcialmente calcificadas aórticas y en troncos supraaórticos, de superficie irregular y ulcerada en la aorta descendente. No se observa linfonodos mediastínicos ni axilares aumentados de tamaño. Esqueleto torácico sin lesiones infiltrativas. De altura de aspecto anterior de algunos cuerpos vertebrales dorsales medios. Glándula tiroides aumentada de tamaño, a expensas de varios nódulos sólidos quísticos, extendiéndose al mediastino superior.

Impresión:
Nódulos pulmonares en LSI, de naturaleza indeterminada. Opacidad en vidrio esmerilado en LSD, de probable origen inflamatorio. Ateromatosis aortocoronaria y de vasos supraaórticos. Bocio nodular.